Tomografía computada de tórax
Descripción de hallazgos: Árbol traqueobronquial principal permeable. No se observan focos de condensación. Tenues densidades micronodulares centrolobulillares mal definidas en los lóbulos superiores, de predominio periférico, posiblemente en relación con hábito tabáquico. Nódulo en vidrio esmerilado de 5mm, en el segmento superior del lóbulo inferior izquierdo y dos nódulos de 3 mm en el segmento superior del lóbulo inferior izquierdo, inespecíficos. No se observa derrame pleural ni pericárdico. Corazón de tamaño normal. Grandes vasos mediastínicos de calibre normal con algunas placas marginales calcificadas en aorta. Esqueleto óseo sin alteraciones relevantes. Tiroides aumentada de tamaño, con nódulos hipodensos bilaterales, el mayor a izquierda de 15 mm.
Impresión: Ateromatosis aórtica. Nódulos tiroideos.